Informe de TC de tórax
Antecedentes: Síndrome paraneoplásico. Trastorno psicótico agudo. Tabaquismo detenido y baja de peso.
Hallazgos: Tráquea y bronquios permeables. Atelectasias basales posteriores bilaterales. No se observan focos de condensación ni nódulos mayores de 5 mm. Superficies pleurales normales. Aorta torácica y arteria pulmonar de calibre conservado. Corazón de tamaño normal. Linfonodos hiliares y mediastínicos normales. Esófago con grosor parietal mayor que lo habitual. Linfonodos hiliares y mediastínicos normales. Estructura ósea sin lesiones destructivas o infiltrativas.
Impresión: Atelectasias basales. Engrosamiento inespecífico de la pared del esófago.